Tomografía computada de tórax

Hallazgos:
Tráquea y bronquios principales permeables. Escasas secreciones en el bronquio fuente derecho. Bronquiectasias cilíndricas bilaterales en todos los lóbulos y bronquiectasias varicosas en el lóbulo superior derecho, el que se encuentra disminuido de volumen. Impactaciones mucosas en la vía aérea distal. No se observan focos de condensación. Opacidades en vidrio esmerilado en el segmento posterior del lóbulo superior derecho, superior del lóbulo inferior derecho y en los lóbulos inferiores, mayor a derecha. Enfisema pulmonar centrilobular bilateral moderado. Nódulos pulmonares sólidos en el segmento posterior del lóbulo superior derecho, de 6 mm (61) y otro nódulo sólido de 6 mm en el segmento lateral del lóbulo medio (imagen 153). No se observa derrame pleural. Grandes vasos mediastínicos de trayecto y calibre habituales. Ateromatosis parcialmente calcificada de vasos supraaórticos y aorta, con algunas placas de aspecto irregular en el segmento distal de la aorta torácica descendente. No se observa linfonodos mediastínicos mayores a 10 mm. Corazón de tamaño normal, sin derrame pericárdico. Calcificaciones coronarias y en velos de la válvula aórtica. Mínima cantidad de líquido pericárdico. Lesión ósea esclerótica de bordes radiados de 5 mm y 630 UH en el cuerpo vertebral de T9. Estructura ósea sin lesiones de aspecto agresivo. Calcificación del ligamento longitudinal anterior de la columna vertebral.

Impresión:
Pequeños nódulos sólidos pulmonares derechos, indeterminados. Opacidades en vidrio esmerilado bilaterales, que pueden estar en contexto de un proceso inflamatorio. Enfisema pulmonar. Bronquiectasias bilaterales y atelectasia parcial del lóbulo superior derecho. Ateromatosis supraaórtica y aortocoronaria. Lesión ósea esclerótica del cuerpo vertebral de T9, que dadas sus características morfológicas impresiona corresponder un foco de enostosis.